Informe de TC de tórax
Hallazgos: Arbol tráqueo bronquial principal de calibre normal y permeable. Los nódulos calcificados descritos en el lóbulo superior izquierdo asociado a opacidades lineales de aspecto cicatricial permanecen sin cambios. Pequeño granuloma calcificado en la língula y en el lóbulo medio, también sin cambios. No se observan focos de condensación. No se identifica derrame pleural ni neumotórax. Aorta torácica, arteria pulmonar y troncos arteriales supraaórticos de calibre normal y permeables. Corazón de tamaño normal sin derrame pericárdico. No se observan adenopatías mediastínicas.
Impresión: En este control no se observan signos de diseminación secundaria intratorácica.